Tomografía computada de tórax

Descripción de hallazgos:
Examen técnicamente adecuado, con buena opacificación de la arteria pulmonar y sus ramas. No se observan defectos de llene en el árbol arterial pulmonar compatibles con trombos. Tronco de la arteria pulmonar de 25 mm de diámetro. Ateromatosis calcificada aortica Dilatación del VI. La relación VD/VI menor a 1. Grandes vasos mediastínicos sin alteraciones. No se observan linfonodos mediastínicos aumentados de tamaño. Superficies pleurales y pericardio sin alteraciones. Árbol traqueo-bronquial principal permeable. Bandas atelectásicas basales derechas. Pulmones sin imágenes de condensación ni nódulos sospechosos. Esqueleto torácico sin lesiones traumáticas ni infiltrativas evidentes. Marcapasos en región pectoral izquierda con extremos distales en aurícula y ventrículo derecho.

Impresión diagnóstica:
Examen sin evidencias de tromboembolismo pulmonar. Cardiomegalia. Ateromatosis calcificada aórtica.